Informe de TC de tórax
Hallazgos: Se realiza estudio anatómico del corazón y las arterias coronarias secuencial no contrastado, la estimación del calcio coronario fue de 2148 unidades de Agatson (muy alto riesgo), por lo que no se realiza inyección de medio de contraste. El nacimiento de las arterias coronarias es normal. Extensas placas cálcicas en todas las arterias coronarias. El tronco izquierdo es un vaso corto, que se trifurca. La raíz aórtica y porción ascendente son de calibre normal. Moderada cantidad de placas ateromatosas cálcicas aórticas en raíz y aorta descendente. El tronco de la arteria pulmonar es de calibre normal, mide 27 mm. No se observa derrame pericárdico. Muy pequeña hernia hiatal por deslizamiento. Parénquima pulmonar visible sin alteraciones significativas. Pequeñas bandas atelectásicas basales izquierdas. Disminución difusa de la densidad hepática, compatible con esteatosis.
Impresión: Enfermedad ateromatosa coronaria difusa, con score de calcio de 2148 UA (muy alto riesgo), con alta probabilidad de estenosis significativa. Se sugiere estudio angiográfico convencional. CAD RADS - N. Ateromatosis aórtica.